Hallazgos: Tráquea y bronquios principales permeables y de calibre conservado. Moderado enfisema pulmonar centrolobulillar y paraseptal, mayor en las regiones superiores de ambos pulmones. No se observan nódulos pulmonares. Superficies pleurales normales. Grandes vasos de configuración y calibre conservado. Corazón de tamaño normal. No se observa linfonodos hiliares o mediastínicos aumentados de tamaño. Glándulas suprarrenales normales. Aparente engrosamiento parietal del esófago inferior que puede estar dado por falta de distensión.
Impresión diagnóstica: Examen sin hallazgos sugerentes de compromiso secundario intratorácico. Moderado enfisema pulmonar. Aparente engrosamiento del esófago inferior que podría estar dado por falta de distensión. Se sugiere evaluar en forma dirigida si clínicamente se justifica.